TC de tórax
Hallazgos: Árbol tráqueo-bronquial principal permeable. Grandes vasos mediastínicos de trayecto y calibre normales. Arteria pulmonar central permeable. Pulmones bien insuflados, disminuidos de volumen. Compromiso pulmonar difuso, bilateral de predominio basal caracterizado por panalización, bronquiectasias por tracción y opacidades reticulares. Opacidad en vidrio esmerilado y pequeño foco de condensación en lóbulo inferior derecho. No se observa derrame pleural. Adenopatias paratraqueales, prevasculares, subcarinales y en el hilio derecho. Corazón de tamaño normal.
Impresión: Enfermedad pulmonar difusa con patrón compatible con UIP. Patron de relleno alveolar de lobulo inferior derecho sugerente de foco neumónico sobragregado. Prominentes adenopatías mediastinicas e hiliares, podrían ser reactivas.